Hallazgos:
Vía aérea principal permeable. La mayoría de los nódulos pulmonares descritos en examen previo han aumentado levemente de tamaño y se han hecho confluentes los del segmento basal posterior del LID (imagen 225). En el lado izquierdo la lesión de mayor tamaño no presenta cambios significativos, mide 33 mm (imagen 133). Se ha hecho evidente un pequeño nódulo sólido de 3 mm en el segmento basal posterior del lóbulo inferior derecho (imagen 253) Los cambios cicatriciales y lesiones quísticas sin variaciones. No se identifica focos de condensación. No se observa derrame pleural ni neumotórax. Corazón de tamaño normal. Grandes vasos mediastínicos de calibre y trayecto normales. No se observa linfonodos mediastínicos aumentados de tamaño. Disminución de tamaño de la lesión nodular del músculo pectoral menor a izquierda, mide 8 mm (imagen 58). Esqueleto torácico sin lesiones traumáticas ni infiltrativas evidentes Reservorio de quimioterapia sin cambios.

Impresión diagnóstica:
Control de nódulos pulmonares con leve aumento de tamaño de la mayoría de los nódulos estudiados y aparición de pequeño nódulo basal derecho.